Descripción de hallazgos: Traqueostomizado. Resto del arbol tráqueo-bronquial principal permeable. Catéter venoso yugular izquierdo, con su extremo distal en la aurícula derecha. Derrame pleural bilateral de moderado asociado a atelectasias pasivas bibasales. Engrosamiento septal liso asociado a patrón de vidrio esmerilado parcheado en el parénquima pulmonar. Leve-moderado derrame pericárdico. Corazón de tamaño normal. Grandes vasos mediastínicos de calibre y trayecto normal. No se observa linfonodos mediastínicos aumentados de tamaño. Esqueleto torácico sin lesiones traumáticas ni infiltrativas evidentes. Sonda enteral avanzada hacia abdomen.
Impresión: Signos de engrosamiento septal lineal asociado a vidrio esmerilado parcheado, que puede estar en el contexto de congestión pulmonar. Derrame pleural leve - moderado. Derrame pericárdico leve - moderado.